Tomografía computada de tórax

Hallazgos:
No se identifica zonas de engrosamiento focal o difuso de la pleural. Bandas lineales de aspecto residual en el lóbulo superior izquierdo, posiblemente secuelas de neumonitis actínica (antecedente de Ca de mama). El árbol traqueo bronquial principal se observa permeable. Atelectasia pasiva en las bases pulmonares, secundarias al derrame extenso. No se observa linfonodos mediastínicos aumentados de tamaño. Hernia hiatal.